Hallazgos:
Vía aérea central permeable. Imagen nodular de 3 mm en la pared anterior derecha de la traquea, que persiste posterior a tos. No se observan focos de condensación. Regresión de las opacidades pulmonares bilaterales, con tenues opacidades residulales en vidrio esmerilado peribroncovasculares en los lóbulos superiores, mayores a izquierda. Las colecciones aéreas paracisurales también han disminuido de tamaño. La de mayor tamaño paracisural en el lóbulo superior izquierdo de aproximadamente 45 mm, con algunas imágenes nodulares en su pared. La opacidad para o intracisural basal derecha también ha reducido su tamaño a 13 mm. No se observa derrame pleural ni neumotórax. Grandes vasos mediastínicos de calibre conservado. Corazón de tamaño normal. Linfonodos mediastínicos de tamaño normal.

Impresión:
Regresión significativa de las imágenes pleuropulmonares bilaterales.